Informe de TC de tórax

Hallazgos:
Árbol tráqueo-bronquial principal permeable. Trayecto de aorta tortuoso, de diámetro aumentado en todo su trayecto, Aorta ascendente en su diámetro mayor mide 43 mm, tronco arteria pulmonar 29 mm. Pulmones bien insuflados. Condensación en la base del hemitórax derecho subpleural. Nódulos pequeños en ambos campos pulmonares, mayor a derecha, de 2 a 3 mm, varios calcificados. No se observa derrame pleural. No se observa linfonodos mediastínicos aumentados de tamaño. Corazón aumentado de tamaño. Aorta con ateromatosis cálcica. Fracturas costales derechas arco anterior 7 ª , 9ª y 10ª y arco posterior 11ª. Fracturas antiguas derechas. Signos degenerativos a nivel de columna dorso-lumbar.

Impresión diagnóstica:
Fracturas costales derechas. Nódulos pulmonares pequeños de naturaleza benigna. Dilatación de aorta ascendente. Cardiomegalia.